Hallazgos:
Árbol tráqueo-bronquial principal permeable. Grandes vasos mediastínicos de trayecto y calibre normal. Calcificaciones parietales aórticas severas en cayado y porción descendente, y en arterias coronarias. Pulmones bien insuflados, sin imágenes de condensación. Leve enfisema paraseptal en lóbulos superiores asociado a patrón reticular de predominio periférico y basal, con bronquiolectasias por tracción. Se observan los siguientes nódulos: Segmento posterior del LSD de 5,5 mm. Lateral del LM de 8,4 mm. Posterior del LID de 9,5 mm. Anterior del LII 10 mm. No se observa derrame pleural. Adenopatía subcarinal calcificada. Adenopatía paratraqueal inferior de 18mm. Corazón de tamaño normal.

Impresión diagnóstica:
Signos de enfermedad pulmonar intersticial con patrón de enfisema asociado a fibrosis. Nódulos pulmonares de naturaleza indeterminada, considerar control con TC en 3 o 6 meses.